Hallazgos:
Árbol tráqueo-bronquial principal permeable. Grandes vasos mediastínicos de trayecto y calibre normal. No se observan imágenes de tromboembolismo pulmonar. Banda atelectásica basal izquierda. Engrosamiento del intersticio axial y periférico, asociado a opacidades en vidrio esmerilado centrolobulillares. Derrame pleural bilateral de leve cuantía. No se observa linfonodos mediastínicos aumentados de tamaño. Corazón de tamaño normal. Ateromatosis cálcica de la aorta y ramas principales. Calcificación de arterias coronarias.

Impresión diagnóstica:
Examen negativo para tromboembolismo pulmonar. Los hallazgos descritos son compatibles con congestión pulmonar de origen cardiaco. Ateromatosis cálcica aórtica y de arterias coronarias.